TOMOGRAFÍA COMPUTADA DE TÓRAX

HALLAZGOS:
Árbol tráqueo-bronquial principal permeable. Grandes vasos mediastínicos de trayecto y calibre normal. Pulmones bien insuflados, sin imágenes de condensación. Atelectasias basasles subsegmentarias. Opacidades basales, mayores a derecha, de aspecto residual. Nodulo de 3 mm en segmento medial de LM Nodulo paracisural izquierdo de 3 mm. No se observa derrame pleural. Linfonodo mediastinico paracardiaco derecho de 7 mm en el eje menor. Adenopatia cervical izquierda de 10 mm de diámetro menor. Linfonodo hiliar derecho calcificado. Corazón de tamaño normal.

IMPRESIÓN DIAGNÓSTICA:
Pequenos nodulos pulmonares de naturaleza indeterminada Adenopatia cervical izquierda y paracardiaca derecha.